Descripción de hallazgos:
Árbol tráqueo bronquial principal permeable. Traqueostomía bien posicionada, con extremo distal en la tráquea a 51 mm de la carina. Leve derrame pleural derecho asociado a neumotórax laminar residual, con tubo pleural con extremo distal contactando la pleura parietal hacia los segmentos superiores en su aspecto lateral. Persisten condensaciones en ambos lóbulos inferiores de algo menor cuantía que en estudio anterior. Han aparecido áreas de vidrio esmerilado y de relleno alveolar bilateral en los lóbulos superiores, y en relación a la zona de la biopsia pulmonar. Se asocian a nódulos peribronquiales mal definidos. Corazón de tamaño normal. Grandes vasos de calibre y trayecto conservado. Linfonodos mediastínicos aumentados en número, existe una adenopatía paratraqueal inferior derecha de hasta 14 mm. Catéter venoso central yugular derecho con extremo distal en vena cava superior, insinuándose en aurícula derecha. Sonda enteral avanzada hasta segunda porción del duodeno. Signos de espondilosis dorsal. Alambre de cerclaje esternal continuos, sin fracturas.

Impresión:
Foco de condensación de lóbulos superiores de reciente aparición, que puede estar en contexto inflamatorio-infeccioso. Focos de condensación bibasales de menor tamaño que en estudio previo. Derrame pleural derecho y neumotórax laminar derecho, con tubo pleural bien situado. Resto del examen sin variaciones.